Tomografía computada de tórax

Hallazgos:
Tráquea y bronquios permeables, de calibre conservado. Parénquima pulmonar de estructura normal, sin focos de condensación no nódulos sospechosos. Opacidades lineales basales izquierdas, que corresponden a atelectasias subsegmentarias o bandas cicatriciales. No se observa derrame pleural. Grandes vasos del mediastino de trayecto y calibre conservado. Corazón de tamaño normal. No se observan adenopatías hiliares o mediastínicas. Cambios secundarios a esófago gastrectomía con ascenso de colon. Lesión parcial de parénquima hepático a través del hiato esofágico. No se observan lesiones óseas. Prótesis mamarias.

Impresión diagnóstica:
Cambios post quirúrgicos de esófago gastrectomía. No se observan signos de recidiva o diseminación secundaria.